Hallazgos:
Árbol tráqueo-bronquial principal permeable. Pulmones bien insuflados, sin imágenes de condensación. Se observan nódulos sólidos de los siguientes segmentos: · Apicoposterior del LSI, de 9 mm (previo 5 mm). · Superior del LII: 3 mm (de reciente aparición). · Basal lateral del LII: dos nódulos de 2 y 3 mm en (previo había uno de 2 mm). · Língula: 3 mm (sin cambios). · Anterior del LSI: dos nódulos de 3 y 2 mm (uno de reciente aparición). · Posterior del LID: 2 mm, sin cambios. No se observa derrame pleural. Grandes vasos mediastínicos de trayecto normal. La aorta ascendente mide 42 mm y la descendente 28 mm. El tronco de la pulmonar mide 27 mm. No se observa linfonodos mediastínicos aumentados de tamaño. Corazón de tamaño normal.

Impresión diagnóstica:
Nódulos pulmonares bilaterales. El nódulo del LSI ha aumentado de tamaño, y se observan otros nódulos pequeños de reciente aparición. Dilatación de la aorta ascendente.